Informe de TC de tórax

Hallazgos:
Árbol tráqueo-bronquial principal permeable. Grandes vasos mediastínicos de trayecto y calibre normal. Calcificaciones parietales marginales en arco de la aorta No se observa linfonodos mediastínicos aumentados de tamaño Pulmones bien insuflados, sin condensación Nódulo pulmonar de 4 mm en el segmento anterior del LSI y de 8 mm en el segmento lingular inferior, sin cambios. No se observa derrame pleural. Corazón de tamaño normal.

Impresión:
Nódulos pulmonares sin cambios con respecto a examen previo